TC de tórax
Antecedentes clínicos: Toracotomía por hidatidosis pulmonar. Derrame pleural izquierdo en estudio.
Hallazgos: Tráquea y bronquios principales permeables. Engrosamiento de paredes bronquiales moderado en el lóbulo inferior izquierdo. Este lóbulo se observa disminuido de volumen y con bandas parenquimatosas cicatriciales. En las regiones peribroncovasculares y centrolobulillares se observan opacidades con atenuación en vidrio esmerilado de contornos mal delimitados y algunos nódulos con morfología de árbol en brote. En el resto del parénquima no se observan focos de condensación ni nódulos sospechosos. No se identifica derrame pleural. La superficie pleural izquierda levemente engrosada y con algunas calcificaciones, con mayor probabilidad secuelares de su toracotomía previa. Aorta torácica y arteria pulmonar de calibre conservado. Corazón de tamaño normal. Linfonodos hiliares y mediastínicos de tamaño normal. Estructura ósea sin lesiones destructivas o infiltrativas.
Impresión: Hallazgos compatibles con un compromiso infeccioso bronquial, peribronquial y de la vía aérea distal en el lóbulo inferior izquierdo. Cambios post quirúrgicos en el lóbulo inferior izquierdo. Leve engrosamiento pleural izquierdo secuelar.